DESCRIPCIÓN DE HALLAZGOS: Árbol traqueo-bronquial principal permeable. No se observa focos de condensación. Pequeños nódulos calcificados derechos de hasta 2 mm, benignos. Pequeño nódulo de 3 mm en el segmento lateral del lóbulo medio (imagen 161). No se observa nódulos pulmonares sospechosos. Superficies pleurales y pericardio sin alteraciones. Corazón de tamaño conservado. Grandes vasos mediastínicos de trayecto y calibre conservados, con calcificaciones parietales aorticas. No se observa linfonodos mediastínicos mayores de 10mm. Esqueleto torácico sin lesiones traumáticas ni infiltrativas evidentes.
IMPRESIÓN: Examen sin hallazgos de significado patológico.